DESCRIPCIÓN DE HALLAZGOS: Examen con buena opacificación de la arteria pulmonar, artefacto de movimiento respiratorio basal izquierdo. No se identifica nuevos trombos y los antes descritos han disminuido de tamaño. Ha aumentado obstrucción extrínseca de la arteria pulmonar derecha, que determina flujo filiforme. Leve aumento de calibre del tronco pulmonar hasta 29 mm. No hay paso de contraste hacia el lóbulo medio, que antes era mínimo. Ha disminuido significativamente el derrame pleural y el derrame pericárdico, actualmente leve. El bolsillo pericárdico de mayor tamaño es anterolateral derecho, mide 17 mm. Drenajes pleurales en espacio pleural basal lateral. Drenaje pericárdico bien posicionado anterior al ventrículo izquierdo. La masa neoplásica conocida del lóbulo superior derecho ahora presenta dos cavitaciones, está rodeada de vidrio esmerilado y engrosamiento septal en dicho lóbulo, se extiende al mediastino invadiendo la vena cava superior, todas las estructuras del hilio derecho, la vena pulmonar superior derecja, la arteria pulmonar derecha y posiblemente la aurícula izquierda, además rodea la aorta ascendente en más de un 50% de la circunferencia y se extiende a la pared torácica superior, con osteólisis del segundo arco costal derecho. Lesión osteolítica con componente de partes blandas que compromete los arcos costales cuarto y quinto anteriores izquierdos. Catéter abdominal con extremo distal en vena cava inferior. Resto sin cambios significativos.
IMPRESIÓN: Tromboembolismo pulmonar agudo bilateral, sin signos de progresión. Estenosis filiforme extrínseca de la arteria pulmonar derecha. Leve derrame pleural bilateral y pericárdico, menor que en examen previo. Aparición de cavitaciones en la masa neoplásica superior derecha, conocida.